Informe de TC de tórax

Descripción de hallazgos:
Aorta torácica y sus ramas permeables, de calibre normal en todos sus segmentos, no se identifica hematoma intramural ni flap de disección. Dilatación de arterias bronquiales bilaterales hasta 4,1 mm. Corazón de tamaño normal. Pericardio sin alteraciones. Ateromatosis coronaria. Tronco arterial pulmonar permeable, mide 22 mm de diámetro. Ateromatosis del segmento descendente de la aorta y vasos supraaórticos. Tráquea y bronquios principales permeables. No se identifica focos de condensación ni nódulos sospechosos. Focos de vidrio esmerilado peribroncovasculares los segmentos basales del lóbulo inferior izquierdo. Superficies pleurales sin alteraciones. No se observan adenopatías. Esqueleto torácico sin lesiones óseas de aspecto agresivo. Secuelas de fracturas costales anteriores. Pequeña hernia hiatal por deslizamiento.

Impresión:
Ateromatosis aortocoronaria y de vasos supraaórticos. Dilatación de arterias bronquiales. Focos de vidrio esmerilado en el lóbulo inferior izquierdo, de aspecto inflamatorio.